Descripción de hallazgos: Válvula aórtica de aspecto displásico, con dos rafes severamente calcificados, calcificación severa de los velos, las comisuras y una calcificación profunda del anillo, que se insinúa a la fibrosa mitroaórtica. Los diámetros de la raíz aórtica son de. Anillo 30 Senos 23 Unión seno tubular 26. La aorta ascendente tubular alcanza diámetro de 40 mm. Arco aórtico a izquierda con origen convencional de los troncos supraaórticos, que son permeables. El diámetro de la cara basal 25 mm. Aorta descendente torácica de calibre homogéneo 24 mm. El segmento visible de la aorta abdominal de calibre normal, con principales permeables. Arterias coronarias de origen convencional, con dominancia derecha. hay ateromatosis leve no obstructiva. VI presenta hipertrofia concéntrica severa. Arteria pulmonar de calibre normal. El mediastino prevascular hay una lesión ovalada bien delimitada de 20 mm, con una densidad espontánea de 40 unidades, que no varía significativamente tras la inyección de contraste. La imagen del abdomen superior muestra infiltración grasa hepática difusa.
Impresión diagnóstica: Esclerosis cálcica avanzada de la válvula aórtica, con calcificación severa, válvula aórtica displásica bicúspide tipo Sievers 2. Lesion mediastínica anterior, que puede ser incluso de naturaleza quística, se sugiere estudio complementario con RM del mediastino. Hipertrofia VI. Esteatosis hepática difusa.